Hallazgos:
Árbol traqueo-bronquial principal permeable. Se ha resuelto la lesión nodular subglótica que se observaba en estudio previo. A este nivel la pared traqueal se observa bien delimitada, con conservación del tejido adiposo adyacente. El esófago es de grosor y morfología normal. Han aparecido algunos nódulos y opacidades lineales de contornos irregulares, algunos de ellos ramificados que impresionan ubicados en el árbol bronquial, miden hasta 6 mm de diámetro. La vía aérea adyacente se observa de calibre normal. Nódulo de 3 mm en el lóbulo superior derecho, sin variaciones (imagen 91). En el resto del parénquima no se visualizan nódulos. Superficies pleurales y pericardio sin alteraciones. Corazón de tamaño normal. Grandes vasos mediastínicos de trayecto y calibre normales. No se identifican linfonodos mediastínicos aumentados de tamaño. Esqueleto torácico sin lesiones traumáticas ni infiltrativas evidentes. Implantes mamarios bilaterales. Hernia hiatal con estómago con cambios postquirugicos.

Impresión diagnóstica:
Resolución de la lesión nodular subglótica. Nódulos pulmonares derechos inespecíficos, que impresionan ubicados en la vía aérea, no visualizados en estudio previo. Pudieran ser de origen inflamatorio. Se sugiere controlar.